Informe de TC de tórax

Hallazgos:
Arbol traqueobronquial principal permeable. No se observan imágenes de condensación, derrame pleural ni neumotórax. Persiste nódulo pulmonar en segmento basal lateral izquierdo de 7 mm, sin cambios significativos con respecto a examen previo. Nódulos sólidos menores de 4 mm en LM y lóbulo superior derecho, estables. No se observa linfonodos mediastínicos aumentados de tamaño. Grandes vasos mediastínicos de calibre normal, la aorta ascendente mide 28 mm y el tronco de la arteria pulmonar 28 mm. Corazón de tamaño normal. No se observa derrame pericárdico. Calcificación de la glándula suprarrenal derecha y lesión nodular parcialmente calcificada en el segmento hepático VII, sin cambios significativos con respecto a examen previo.

Impresión:
Pequeños nódulos pulmonares de aspecto indeterminado, estables con respecto a examen previo.